TOMOGRAFÍA COMPUTADA DE TÓRAX

DESCRIPCIÓN DE HALLAZGOS:
Al comparar con estudio anterior a disminuido levemente el líquido mediastínico y también el gas a este nivel. Los tubos de drenaje no han cambiado de posición, uno de ellos se ubica en la región superior y otro en la región media e inferior. Hay dos lóculos de líquido en el contorno mediastínico derecho que no ha variado significativamente, comunicados en la región superior miden 1,3 cm de grosor aproximadamente, no directamente relacionados con los tubos de drenaje. Corazón y grandes vasos mediastínicos sin variaciones. Persiste el derrame pleural derecho sin cambios significativos. No se han agregado focos de condensación. Mínimo neumotórax libre y en el espesor del derrame a derecha.